DESCRIPCIÓN DE HALLAZGOS: Tráquea y bronquios principales permeables. Persisten las opacidades reticulares intralobulillares asociadas a vidrio esmerilado y bronquiolectasias por tracción, con gradiente ápico-basal. No se observa panalización. Nódulo sólido de 5 mm en el segmento basal anterior del lóbulo inferior derecho, sin cambios. Nódulo sólido de 5 mm en el segmento lingular inferior, sin cambios. Superficies pleurales y pericardio sin alteraciones. Corazón de tamaño normal. Grandes vasos mediastínicos de trayecto y calibre normal. Prótesis valvular aórtica. Electrodos de estimulación epicárdicos. No se observan linfonodos mediastínicos aumentados de tamaño. No se observan lesiones óseas destructivas. Asas de esternotomía continuas.
IMPRESIÓN: Enfermedad pulmonar difusa compatible con NSIP asociada a enfermedad del tejido conectivo, sin cambios significativos respecto a estudio previo. Nódulos pulmonares en LID y língula de naturaleza indeterminada, sin cambios.